Tomografía computada de tórax

Descripción de hallazgos:
Vía aérea principal permeable. No se observan imágenes de condensación ni nódulos sospechosos. Superficies pleurales sin alteraciones. Corazón de tamaño normal, sin derrame pericárdico. Grandes vasos mediastínicos de trayecto y calibre normales. No se observan adenopatías mediastínicas. Linfonodos hiliares derechos calcificados. Pequeñas adenopatías redondeados axilares bilaterales menores de 10 mm. Escaso tejido tímico de aspecto normal. Esqueleto torácico sin lesiones de aspecto agresivo.

Impresión diagnóstica:
Sin hallazgos pulmonares de significado patológico. Pequeñas adenopatías redondeadas axilares bilaterales, inespecíficas.